TOMOGRAFÍA COMPUTADA DE TÓRAX
HALLAZGOS: Árbol traqueobronquial principal permeable. No se observa imágenes de condensación. Han aparecido varios nódulos pulmonares sólidos bilaterales, de distribución al azar, de distintos tamaños, con realce heterogéneo, los mayores ubicados en el lóbulo inferior derecho, de hasta 17 mm (imagen 232). Pericardio y superficies pleurales sin alteraciones. Grandes vasos del mediastino permeables y de calibre conservado. Corazón de tamaño normal. No se observa adenopatías mediastínicas. Reservorio de quimioterapia en región pectoral derecha, con catéter con extremo distal insinuado en aurícula derecha. Esqueleto torácico sin lesiones de aspecto infiltrativo.
IMPRESIÓN: Nódulos pulmonares bilaterales, de reciente aparición, con aspecto de implantes secundarios.